Hallazgos: Árbol traqueo-bronquial principal permeable. En segmento basal posterior del LID se observa una masa solida, de bordes espiculados, con base pleural y realce heterogeneo, que mide 47 x 33 x 25 mm. Esta masa no impresiona invadir la pared toracica adyacente. En el segmento apical del LSD se observa otra lesion solida, espontaneamente densa, de 8 x 12 x 26 mm, que retrae el parenquima adyacente, con algunos fenomenos atelctasicos de aspecto cicatricial asociados. Enfisema paraseptal y centrolobulillar bilateral de predominio hacia los lobulos superiores. Tenues cambios reticulares fibroticos pulmonares bibasales. Corazón de tamaño normal. No se observa derrame pericárdico. Grandes vasos mediastínicos de trayecto y calibre normales Masa mediastinica expansiva solida en situacion subcarinal, de 37 x 53 x 50 mm., que contacta y desplaza las estructuras adyacentes, particularmente el esofago, el que se muestra comprimido y desplazado hacia la izquierda a este nivel, sin un claro plano de separacion con la masa descrita. Esta masa se asocia a la presencia de adenopatias paratraqueales inferiores e hiliares derechas, estas ultimas de aspecto necrotico, que miden hasta 11 mm. No se observa derrame pleural. Esqueleto torácico sin lesiones óseas destructivas.
Impresión: Masa pulmonar derecha de aspecto neoplásico asociada a la presencia de una masa mediastínica subcarinal y adenopatias hiliares y mediastinicas derecha, con aparente compresión secundaria del esófago. Lesión nodular solida del LSD, que dadas sus características impresiona corresponder mas a una lesión secuelar. Enfisema pulmonar bilateral y mínimos fenómenos fibroticos bibasales.